TOMOGRAFÍA COMPUTADA DE TÓRAX

HALLAZGOS:
Vía aérea principal permeable, con algunas secreciones. Tubo endotraqueal con extremo distal insinuado en el bronquio fuente derecho. Extensos focos de condensación que comprometen el lóbulo superior derecho, principalmente los segmentos apical y anterior y gran parte de los lóbulos inferiores. Opacidades en vidrio esmerilado en el lóbulo superior izquierdo. Derrame pleural laminar bilateral. Tubos de drenaje pleurales bilaterales, con extremos distales en las regiones posterosuperiores de los hemitórax. Neumotórax laminar bilateral. Grandes vasos mediastínicos permeables, sin cambios. Catéter de arteria pulmonar con extremo distal en rama lobar inferior izquierda. Cámaras cardíacas sin cambios. Catéter central derecho con extremo distal en vena cava superior y catéter central izquierdo con extremo distal en vena innominada. Linfonodos mediastínicos aumentados de tamaño hasta 12 mm. Sonda enteral avanzada a abdomen. Aumento de densidad del tejido adiposo y leve cantidad de líquido en el mediastino, sin colecciones delimitadas. Aumento de la densidad del tejido adiposo subcutáneo toracoabdominal, compatible con edema. Esternotomía media sin alteraciones. Electrodos epicárdicos.

IMPRESIÓN:
Hallazgos compatibles con neumonia multifocal. Tubo traqueal en posición baja. Resto del examen sin cambios significativos.